Hallazgos: Examen con leve artefacto de movimiento por latido cardíaco que no afecta a la interpretación, con buena opacificación de la arteria pulmonar y sus ramas. No se observan defectos de llene en el árbol arterial pulmonar compatibles con trombos. Tronco de la arteria pulmonar de 25 mm de diámetro. Cámaras cardiacas de tamaño conservado, con relación VD/VI < 1. Grandes vasos mediastínicos sin alteraciones. No se observan linfonodos mediastínicos aumentados de tamaño. Superficies pleurales y pericardio sin alteraciones. Catéter de hemodiálisis yugular derecho con extremo distal en aurícula derecha. Árbol traqueo-bronquial principal permeable. Pulmones adecuadamente insuflados, sin imágenes de condensación ni nódulos. Esqueleto torácico sin lesiones traumáticas ni infiltrativas evidentes.
Impresión: Examen sin evidencias de tromboembolismo pulmonar.